Descripción de hallazgos: Adecuado contraste de la arteria pulmonar y sus ramas, no se identifica defectos de llenado sugerentes de trombos. Tronco de la arteria pulmonar de calibre normal. Corazón de tamaño conservado, no se observa derrame pericárdico. Aorta torácica permeable y de calibre normal, con calcificaciones parietales. También se observa calcificaciones en arterias coronarias. No se observaron adenopatías ni derrame pleural. Atelectasias en banda en los lóbulos inferiores, algo mayores a izquierda. Vía aérea principal permeable. Catéter central derecho con extremo distal en aurícula derecha. No se observa lesiones óseas destructivas. Alteración difusa de densidad ósea, posiblemente en contexto de nefropatía crónica. Secuelas de fracturas costales anteriores bilaterales.
Impresión: Sin evidencia de tromboembolismo pulmonar. Atelectasias bibasales. Ateromatosis aortocoronaria.